INFORME DE TC DE TÓRAX

HALLAZGOS:
Artefacto de movimiento cardiaco, que degrada la calidad del estudio. Adecuada opacificación de la arteria pulmonar y sus ramas. No se observan defectos de llene en el árbol arterial pulmonar compatibles con trombos. Tronco de la arteria pulmonar de 22 mm de diámetro. Cámaras cardiacas de tamaño conservado, con relación VD/VI < 1. Aorta de calibre normal. No se observan linfonodos mediastínicos aumentados de tamaño. Superficies pleurales y pericardio sin alteraciones. Ascenso del hemidiafragma derecho. Árbol traqueo-bronquial principal permeable. Atelectasias subsegmentarias en lóbulos inferiores. No se observan imágenes de condensación ni nódulos sospechosos. Esqueleto torácico sin lesiones traumáticas ni infiltrativas evidentes. Disminución difusa de la densidad del parénquima hepático, compatible con infiltración grasa.

IMPRESIÓN:
Examen sin evidencias de tromboembolismo pulmonar. Atelectasias subsegmentarias bibasales. Esteatosis hepática difusa.